Tomografía computada de tórax

Hallazgos:
Tráquea con morfología en vaina de sable, como se observa en casos de EPOC. Leve engrosamiento las paredes bronquiales. Enfisema centrilobular de predominio apical bilateral destructivo, centroacinar, paraseptal y panacinar. Sin condensación o nódulos mayores de 4 mm. Superficies pleurales normales. Linfonodos mediastínicos e hiliares de tamaño normal. Corazón de tamaño normal. Grandes vasos mediastínicos de trayecto y calibre normal. Ateromatosis con placas calcificadas en aorta, vasos supraaórticos y coronaria izquierda. Cambios degenerativos de columna vertebral. No se observa lesiones infiltrativas en esqueleto torácico. Adenoma suprarrenal izquierdo de 22 mm.

Impresión diagnóstica:
Enfisema pulmonar moderado a severo. Ateromatosis aortocoronaria.